Tomografía computada de tórax
Hallazgos: Vía aérea central permeable. No se observan focos de condensación. Nódulo adosado a la pleura de 5 mm en el segmento lateral del lóbulo medio (imagen 93) y nódulo calcificado de 3 mm en la língula (imagen 87), sin cambios. No se observa derrame pleural. Corazón de tamaño normal. Calcificaciones coronarias. Pericardio sin alteraciones. Grandes vasos mediastínicos de calibre normal, permeables. No se observan linfonodos mediastínicos aumentados de tamaño. Esqueleto torácico sin lesiones destructivas.
Impresión: Tomografía computada de tórax sin evidencia de diseminación de primario conocido. Calcificaciones coronarias.